Informe de TC de tórax
Hallazgos: Tráquea y bronquios principales permeables y de calibre conservado. Pequeña opacidad nodular en el segmento lateral del lóbulo inferior derecho, de aspecto benigno. No se observan focos de condensación ni signos de compromiso intersticial. Superficies pleurales normales. Banda lineal de aspecto cicatricial en el lóbulo superior derecho. Grandes vasos de configuración y calibre conservado. Corazón de tamaño normal. No se observan linfonodos hiliares o mediastínicos aumentados de tamaño. Glándulas suprarrenales normales. Catéter de quimioterapia con extremo en vena cava superior.
Impresión diagnóstica: Examen sin hallazgos sugerentes de diseminación secundaria intratorácica.